INFORME DE TC DE TÓRAX
HALLAZGOS: Aorta torácica permeable y de calibre conservado. No se observa hematomas parietales ni flap de disección, tampoco cambios inflamatorios perivasculares. Presenta placas de ateroma parcialmente calcificadas en todos sus segmentos. Endoprótesis metálica desde la aorta descendente proximal hasta nivel supradiafragmático, a la altura de la vena pulmonar inferior izquierda, permeable, sin signos de complicación. Aneurisma trombosado de la aorta descendente torácica, con un diámetro máximo del vaso este nivel de 51 mm. Orígenes de los troncos supraaórticos permeables, con placas de ateroma parcialmente calcificadas parietales. Tronco de la arteria pulmonar de calibre normal, permeable, así como sus ramas principales. Corazón de tamaño normal, no se observa derrame pericárdico. Calcificaciones coronarias. El origen de las arterias coronarias normal. No se observa adenopatías. Hernia hiatal por deslizamiento. No se identifica derrame pleural. Vía aérea principal permeable, de paredes engrosadas, con secreciones en el lumen de la tráquea y bronquios fuentes. No se observa focos de condensación. Engrosamiento septal y opacidades en vidrio esmerilado subpleurales bibasales, con escasas bronquiolectasias por tracción. No se observa panal. Nódulo sólido de 4 mm en el segmento lateral del lóbulo medio (imagen 252). Esqueleto torácico sin lesiones infiltrativas o traumáticas.
IMPRESIÓN: Aneurisma de aorta descendente tratado con endoprótesis metálica, sin signos de complicación. Ateromatosis aortocoronaria y de troncos supraaórticos. Hernia hiatal por deslizamiento. Leves cambios fibróticos pulmonares bibasales. Pequeño nódulo pulmonar del lóbulo medio, de naturaleza indeterminada.